INFORME DE TC DE TÓRAX
DESCRIPCIÓN DE HALLAZGOS: Árbol traqueo-bronquial principal permeable. No se observan bronquiectasias. Leve engrosamiento bronquial en los lóbulos superiores. Opacidades nodulares centrolobulillares y peribronquiales en los segmentos anteriores de ambos en lóbulos superiores, de aspecto inflamatorio. Escasas imágenes de impactación mucosa en el lóbulo medio. Escaso reticulado subpleural en la base derecha, hacia lateral, aislado. Pulmones sin imágenes de condensación. Tenue patrón en mosaico bilateral, con algunas áreas que cumplen criterios de atrapamiento aéreo en los cortes en espiración. No se observan nódulos pulmonares mayores de 3 mm. Mínimo enfisema centrolobulillar. Superficies pleurales sin derrame o engrosamiento. Corazón con prominencia del VI. Aorta levemente elongada con algunas placas calcificadas marginales. Ateromatosis coronaria y de troncos supraaórticos. Resto de los grandes vasos mediastínicos de calibre y trayecto normales. Ganglio paratraqueal derecho levemente aumentado de tamaño, mide 12 mm en el eje menor. No se observa linfonodos hiliares pulmonares aumentados de tamaño. Esqueleto torácico sin lesiones destructivas ni infiltrativas evidentes.
IMPRESIÓN DIAGNÓSTICA: Signos inflamatorios de la vía aérea distal en los lóbulos superiores, asociado a zonas de atrapamiento aéreo. Aterosclerosis aórtica y coronaria.